TC de tórax
Hallazgos: Examen técnicamente adecuado, con buena opacificación de la arteria pulmonar y sus ramas. No se observan defectos de llene en el árbol arterial pulmonar compatibles con trombos. Dilatación del tronco de la arteria pulmonar, mide 44mm de diámetro. Cardiomegalia a expensas de aumento de tamaño de cámaras cardiacas izquierdas, con relación VD/VI < 1. Grandes vasos mediastínicos de trayecto conservado, con algunas placas ateromatosas calcificadas aorticas y coronarias. Calcificaciones en planos valvulares aortico y mitral. Multiples linfonodos mediastínicos aumentados de tamaño, que miden hasta 39mm a nivel subcarinal. Discreta cantidad de líquido pericárdico. Leve cantidad de derrame pleural bilateral. Tubo endotraqueal con extemo distal en adecuada ubicación. Árbol traqueo-bronquial principal permeable. Pulmones moderadamente insuflados, con mínimo enfisema pulmonar paraseptal apical. Condensación atelectásica completa del lóbulo inferior izquierdo y pequeña atelectasia subsegmentaria basal derecha.
Impresión diagnóstica: Examen sin evidencias de tromboembolismo pulmonar. Posible hipertensión pulmonar. Atelectasia del LII Leve cantidad de derrame pleural bilateral. Adenopatías mediastínicas. Cardiomegalia.